TC de tórax
Hallazgos: Adecuada opacificación de la arteria pulmonar y de sus ramas, identificando un defecto de llene para el segmento posterior del LSD y que se extiende hacia algunas de sus ramas subsegmentarias. Tronco de la arteria pulmonar de 3mm. Corazón de tamaño normal, con relación del VD/VI impresiona mayor de 1. Calcificaciones en vasos coronarios. Árbol traqueo-bronquial principal permeable. Tubo endotraqueal bien posicionado. Han disminuido en densidad y extensión las condensaciones y opacidades en vidrio esmerilado bilaterales, persistiendo algunos focos de predominio posterior y basal. Superficies pleurales y pericardio sin alteraciones. Aorta torácica de calibre conservado, con una placa ateromatosa mixta en el arco. Catéter venoso central derecho con extremo en vena cava superior y catéter central izquierdo insinuado en vena cava superior. No se observa linfonodos mediastínicos mayores de 10 mm. Esqueleto torácico sin cambios Sonda enteral con extremo infradiafragmático.
Impresión: Tromboembolismo pulmonar agudo segmentario del LSD asociado a algunos signos de sobrecarga ventricular derecha. Disminución de densidad y tamaño de las opacidades pulmonares multifocales. Dilatación del tronco de la arteria pulmonar. Ateromatosis coronaria y aórtica. Resto sin cambios.